TC de tórax
Hallazgos: Traquea y bronquios principales permeables. Lobectomía superior izquierda. Bronquiectasias cilíndricas y aumento de grosor de las paredes bronquiales en el lobulo superior derecho. Mosaico de perfusión en ambos campos pulmonares. Foco de enfisema centrolobulillar y paraseptal en el segmento basal medial del lóbulo inferior derecho. Aumento de grosor de los septos interlobulillares en el lobulo superior derecho y lóbulo inferior izquierdo. Nódulo sólido en segmento apical LSD de 9x7mm (imagen 174). Nódulo en vidrio esmerilado 9x6mm segmento apical LSD (imagen 49). Grandes vasos mediastínicos de calibre normal. No se observa linfonodos mediastínicos aumentados de tamaño. Corazón de tamaño normal. No se observa derrame pleural. Fractura antigua arco posterior 6ª costilla izquierda.
Impresión: Lobectomía superior izquierda. Bronquiectasias cilindricas en el lóbulo superior derecho. Patrón en mosaico posiblemente secundario a patología de la vía aérea pequeña. Engrosamiento septal interlobulillar de naturaleza indeterminada. Nódulos pulmonares de naturaleza indeterminada (sólido y en vidrio esmerilado) en el lóbulo superior derecho.